Descripción de hallazgos: Defectos de llene en rama interlobar, parcial, y oclusión total de la rama para segmento anterior del lóbulo superior derecho en territorio arterial pulmonar. Arbol traqueo bronquial principal permeable. Parénquima pulmonar sin evidencias de compromiso intersticial áreas de condensación ni signos de infarto pulmonar. No observo derrame pleural. El tronco de la arteria pulmonar es de calibre normal. La relación de diámetro entre ventrículo derecho y ventrículo izquierdo es menor a 1. Corazón de tamaño normal.
Impresión: Tromboembolismo pulmonar a derecha. No hay signos de hiper tensión pulmonar ni sobrecarga del VD. Tampoco se demuestra hallazgo sugerente de neoplasia intra torácica.